TC de tórax

Hallazgos:
Examen técnicamente adecuado, con buena opacificación de la arteria pulmonar y sus ramas. No se observan defectos de llene en el árbol arterial pulmonar compatibles con trombos. Tronco de la arteria pulmonar de 26 mm de diámetro. Cámaras cardiacas de tamaño conservado, con relación VD/VI < 1. Grandes vasos mediastínicos sin alteraciones. No se observan linfonodos mediastínicos aumentados de tamaño. Superficies pleurales y pericardio sin alteraciones. Árbol traqueo-bronquial principal permeable. Tenues opacidades en vidrio esmerilado redondeadas de ubicación central y periférica, presentes en todos los segmentos pulmonares. No se observa foco de condensación, derrame pleural ni neumotórax. Esqueleto torácico sin lesiones de aspecto agresivo. Espondilosis dorsal.

Impresión diagnóstica:
Examen sin evidencias de tromboembolismo pulmonar. Tenues opacidades en vidrio esmerilado parcheadas bilaterales, de naturaleza indeterminada. Considerar dentro del diagnóstico diferencial compromiso inflamatorio - infeccioso, debiendo incluir infección por Covid - 19.